TC de tórax

Descripción de hallazgos:
Via aérea central permeable. Estructuras vasculares mediastinicas de trayecto y calibre normales. No se observa linfonodos mediastinicos aumentados de tamaño. Corazón de tamaño normal. Superficie pleural lisa. Leve enfisema paraseptal y centrolobulillar en lobulos superiores. Pequeños nódulos pulmonares inespecíficos en el LSI (imagen 95,104,124) y LII (imagen 144,208), menores de 5 mm de diámetro. Leve dilatación del esófago, con contenido liquido en su lumen. Acentuación de la cifosis dorsal y espondilosis multisegmentaria.

Impresión:
Enfisema leve. Pequeños nódulos pulmonares inespecíficos.